Tomografía computada de tórax

Hallazgos:
Examen limitado por artefacto de movimiento respiratorio durante la adquisición. Árbol tráqueo-bronquial principal permeable, con secreciones traqueales. Leve engrosamiento bronquial bilateral. Ha aparecido una opacidad en vidrio esmerilado en el segmento posterior del LSD. Imagen quística en la língula de 12 mm, sin cambios. Atelectasias basales bilaterales subsegmentarias. No se observa derrame pleural. Grandes vasos mediastínicos de trayecto y calibre normales. Defectos de llene lineal centrales compatible con trombos en arteria pulmonar derecha, arteria interlobar, arteria lobar superior derecha y ramas segmentarias del LID, sin cambios respecto a estudio previo. No se observan linfonodos mediastínicos aumentados de tamaño. Corazón de tamaño normal. Sonda enteral con extremo infradiafragmático. Vía venosa central izquierda con extremo en aurícula derecha. Alambres de cerclaje esternal continuos. Hernia hiatal por deslizamiento, con fondo gástrico ascendido al tórax. Nódulos hipodensos tiroídeos bilaterales, sin cambios. Disminución de altura del cuerpo vertebral T12 y fracturas costales derechas antiguas sin cambios.

Impresión diagnóstica:
Opacidad en vidrio esmerilado en lóbulo superior derecho, que puede ser de origen inflamatorio-infeccioso. Tromboembolismo pulmonar derecho sin cambios. Hernia hiatal por deslizamiento. Nódulos tiroídeos.